TC de tórax

Hallazgos:
Árbol traqueo-bronquial principal permeable. Escaso contenido mucoso en la tráquea y bronquios fuentes, que no se moviliza con la tos. Foco de condensación y atelectasia de los segmentos basales, mayor en el LII, con broncograma aéreo. En el lóbulo inferior derecho presenta un patrón de respeto lobulillar basal posterior. Bandas atelectásicas en el lóbulo medio y língula. Pequeñas calcificaciones focales parenquimatosas izquierdas, inespecíficas. Engrosamiento septal periférico, liso y bilateral, en lóbulos superiores asociado a pequeñas condensaciones periféricas. Granuloma calcificado de 6 mm en el ápice izquierdo. No se observan nódulos mayores de 4 mm. Derrame pleural en laminar bilateral y atelectasia pasiva a derecha. Corazón de tamaño normal. Leve cantidad de líquido pericárdico. Grandes vasos mediastínicos de trayecto y calibre normales. No se observan linfonodos mediastínicos aumentados de tamaño. Esqueleto torácico sin lesiones traumáticas ni infiltrativas evidentes. Pequeño nódulo suprarrenal izquierdo de 11 mm ( de hasta 14 UH), sospechoso de un adenoma.

Impresión diagnóstica:
Condensación y atelectasia basal bilateral, mayor a izquierda. En el diagnóstico diferencial cabe mencionar un compromiso infeccioso de presentación atípica o una enfermedad inflamatoria ¿Autoinmune? Derrame pleural bilateral laminar.